Tomografía computada de tórax

Hallazgos:
Traquea y bronquios principales permeables.Acumulos de secreciones en las paredes de la tráquea. Engrosamiento de las paredes bronquiales. Acentuado compromiso enfisematoso paraseptal y centrolobulillar con compromiso predominante en lóbulos superiores. Tenuea aumento de atenuación en los lóbulos inferiores posiblemente por redistribución vascular. Bandas atelectásicas en el lóbulo medio y en la língula. Nódulo semisólido de 5 mm en el segmento basal posterior del lóbulo inferior derecho. Nódulos sólidos de 3 y 4 mm en el segmento basal lateral y basal posterior de lóbulo inferior izquierdo respectivamente. No se identifican imágenes de condensación. Grandes vasos mediastínicos de trayecto y calibre normal. Placas de ateroma con calcificaciones de la aorta y de los vasos supraaórticos. Corazón de tamaño normal. No se observa derrame pleural. No se observa linfonodos mediastínicos aumentados de tamaño. Linfonodos del ligamento gastrohepático y supraclavicular izquierdo de tamaño aumentado. Engrosamiento parietal circunferencial focal del esófago, que se extiende aproximadamente por 5 cms hacia proximal de la unión esófagogástrica y que se asocia con aumento del calibre proximal del esófago el que presenta contenido líquido.

Impresión diagnóstica:
Engrosamiento parietal focal del segmento distal del esófago de aspecto neoplásico. Adenopatías del ligamento gastrohepático y supraclavicular izquierda. Nódulos sólidos y semisólido de ambos lóbulos inferiores de naturaleza indeterminada. Enfisema severo con predominio en lóbulos superiores. Signos sugerente de enfermedad de la vía aérea. Ateromatosis aórtica y de los troncos arteriales supraaórticos.